TC DE TÓRAX
DESCRIPCIÓN DE HALLAZGOS: Cambios postquirúrgicos de la aorta ascendente, con prótesis tubular, con diámetro de 32 mm. Laguna de contraste semilunar adyacente al seno de Valsalva no coronario, que impresiona corresponder a una jareta o a un repliegue en el extremo proximal de la prótesis. Morfología valvular tricúspide. Aorta torácica permeable, de calibre normal, no se observan flap de disección, hematomas intramurales ni pseudoaneurismas. Extensa ateromatosis cálcica del arco aórtico y aorta descendente. Troncos supraaórticos permeables, de calibre normal, con algunas placas calcificadas. Clips de hemostasia adyacentes al tronco braquiocefálico derecho. Arterias coronarias de origen convencional, con algunas placas calcificadas, dominancia izquierda, CD de escaso desarrollo. Corazón de tamaño normal, no se observa derrame pericárdico. Cables de estimulación epipericárdica. Tronco de la arteria pulmonar de calibre normal, mide 28 mm. No se identifican defectos de llene sugerentes de trombos. No se observan linfonodos mediastínicos aumentados de tamaño. Vía aérea principal permeable. Engrosamiento difuso de las paredes bronquiales, impactaciones mucosas en vía aérea distal en lóbulos inferiores. No se observan focos de condensación. Leve enfisema centrolobulillar y paraseptal. Nódulos sólidos en el segmento basal lateral del lóbulo inferior derecho, de 6 mm (imagen 247), de 5 mm en el segmento basal anterior del lóbulo inferior derecho (263, otro de 7 mm en el lóbulo medio (imagen 203) y opacidad focal subsólida subpleural en el segmento superior del lóbulo inferior derecho (211) de 6 mm. No se observa derrame pleural ni neumotórax. Alambres de esternotomía continuos. No se observan lesiones óseas de aspecto agresivo. Aumento de tamaño de la glándula tiroides, con un gran nódulo izquierdo con extensión al mediastino superior. Pequeña hernia hiatal por deslizamiento.
IMPRESIÓN: Cambios post quirúrgicos de aorta ascendente, sin evidencia de complicación. Ateromatosis aortocoronaria. Enfisema pulmonar. Nódulos pulmonares derechos, indeterminados. Bocio nodular endotorácico. Hernia hiatal.